Informe de TC de tórax
Hallazgos: Vía aérea central permeable. Engrosamiento difuso de las paredes bronquiales. Regresión completa del foco de condensación del lóbulo inferior derecho. Significativa disminución de las áreas de relleno alveolar del lóbulo inferior izquierdo, al igual que de la banda atelectásica del segmento basal anteromedial. Persistencia de la opacidad nodular focal mixta ubicada en el segmento apicoposterior del lóbulo superior izquierdo, en relación a la cisura mayor, con progresión del componente quístico en su espesor, actualmente mide 33 mm en su eje mayor. Ha aparecido un pequeño foco de relleno alveolar adyacente, en el segmento superior del lóbulo inferior izquierdo. Enfisema paraseptal sustancial, con bulas en la base derecha de hasta 44 mm de espesor. No se identifica derrame pleural. Aneurisma sacular de la aorta descendente a la altura del bronquio fuente izquierdo, de 49 mm, sin cambios. No se identifica adenopatías mediastínicas. Corazón de tamaño normal. Ateromatosis calcificada arterias coronarias. Derrame pericárdico laminar. Arteria pulmonar levemente aumentada de calibre, mide 31 mm. Imágenes focales hepáticas y renal izquierda de aspecto quístico. Resto del estudio sin cambios significativos.
Impresión: Regresión completa de la condensación lobar inferior derecha. Significativa disminución de las áreas de relleno alveolar del lóbulo inferior izquierdo. Persistencia de la opacidad nodular mixta del segmento apicoposterior de lóbulo superior izquierdo. Se sugiere controlar. Extenso enfisema pulmonar. Estabilidad del aneurisma sacular de aorta descendente.